TOMOGRAFÍA COMPUTADA DE TÓRAX

HALLAZGOS:
Pulmones muy hipoinsuflados y con artefacto de movimiento que limita la interpretación del examen. Persisten las opacidades en vidrio esmerilado y han aumentado las atelectasias subsegmentarias, de aspecto hipoventilatorio. Resolución del derrame pleural laminar derecho y disminución del izquierdo, actualmente mínimo. Corazón de tamaño normal. Discreto derrame pericárdico, sin cambios. Grandes vasos mediastínicos permeables y de calibre normal. No se observan adenopatías mediastínicas ni axilares. Resto sin cambios significativos.